INFORME DE TC DE TÓRAX
HALLAZGOS: Árbol traqueo-bronquial principal permeable. Engrosamiento bronquial y secreciones en bronquios segmentarios y subsegmentarios del segmento posterior del lóbulo superior derecho. Relleno alveolar y vidrio esmerilado, asociados a pequeños nódulos centrolobulillares en el mismo segmento, con disminución significativa con respecto a examen previo. Han aparecido pequeños focos de relleno alveolar periféricos en el lóbulo medio. Opacidades reticulares y en vidrio esmerilado periféricas, de predominio en los lóbulos inferiores, con aisladas bronquiolectasias por tracción, de menor cuantía que en examen previo. No se observa nódulos pulmonares mayores de 5 mm. Superficies pleurales y pericardio sin alteraciones. Corazón de tamaño normal. Grandes vasos mediastínicos de trayecto y calibre normales. Placas de ateroma parcialmente calcificadas en aorta descendente. No se observa linfonodos mediastínicos aumentados de tamaño. Esqueleto torácico sin lesiones. Reservorio subcutáneo pectoral derecho con catéter con extremo distal en vena cava superior.
IMPRESIÓN: Examen sin imágenes compatibles con diseminación secundaria. Disminución de los cambios inflamatorios bronquiales y parenquimatosos del lóbulo superior derecho. Pequeños focos de relleno alveolar en el lóbulo medio. Signos de enfermedad pulmonar intersticial, de menor cuantía que en examen previo.